Informe de TC de tórax

Hallazgos:
Tráquea y bronquios principales permeables y de calibre normal. En el parénquima pulmonar se observa una calcificación parenquimatosa en el lóbulo medio de 7 mm. de diámetro, sin significado patológico actual. Opacidades lineales de aspecto residual también en el lóbulo medio. Condensación atelectásica en el lóbulo inferior izquierdo y opacidades lineales basales posteriores derecha de similar característica. En el mediastino los grandes vasos presentan configuración y calibre conservado. Pequeña burbuja aérea por delante en el tronco venoso braquio cefálico derecho y otra que se proyecta en el tronco de la arteria pulmonar que parecen tener ubicación intraluminal. Corazón de tamaño normal. Linfonodos mediastínicos de tamaño conservado.

Impresión:
Condensación atelectásica en el lóbulo inferior izquierdo y bandas atelectásicas basales derechas. Calcificación parenquimatosa del lóbulo medio y opacidades lineales, de aspecto residual. Pequeñas burbujas aéreas aisladas en relación a la arteria pulmonar y tronco braquiocefálico derecho en el mediastino que parecen ser intravasculares